Tomografía computada de tórax

Descripción de hallazgos:
Adecuado contraste de arteria pulmonar y ramas segmentarias. No se observan defectos de llene sugerentes de trombos. Arteria pulmonar de calibre normal, mide 25 mm en el tronco. Cámaras cardiacas de tamaño normal, sin desviación de septo y con relación VD/VI menor a 1. Árbol tráqueo-bronquial principal permeable. Aorta de trayecto y calibre normales. Arteria subclavia derecha aberrante como variante. Pulmones bien insuflados, sin imágenes de condensación. No se observa derrame pleural ni neumotórax. No se observa linfonodos mediastínicos aumentados de tamaño.

Impresión:
Examen sin evidencias de tromboembolismo pulmonar.